Informe de TC de tórax
Descripción de hallazgos: Árbol traqueobronquial principal permeable. Secreción escasa en tráquea distal. Retículo de predominio periférico y gradiente ápico basal, con bronquielectasias por tracción bibasales y escasos focos de relleno alveolar en base izquierda. Atelectasias subsegmentarias bibasales y parcial del LM. Superficies pleurales y pericardio sin alteraciones. Grandes vasos mediastínicos de calibre y trayecto normales. Ateromatosis cálcica aórtica y de vasos supra aórticos. Linfonodos mediastínicos paratraqueales inferiores derechos e izquierdos y subcarinales aumentados de tamaño hasta 11 mm, algunos con centro hipodenso. Linfonodos hiliares de hasta 8 mm. Corazón de tamaño normal. Calcificaciones coronarias. Tiroides aumentada de tamaño a expensas del lóbulo izquierdo, multi nodular, destacando un nódulo heterogéneo de 21 mm con calcificación periférica en lóbulo izquierdo. Hernia hiatal por deslizamiento, con gran parte de la cámara gástrica en cavidad toráxica. No se observan lesiones óseas traumáticas ni destructivas en el esqueleto toráxico.
Impresión: Enfermedad pulmonar difusa con elementos de fibrosis. Patrón posible UIP. Adenopatías mediastínicas e hiliares, con mayor probabilidad reactivas. Ateromatosis aorto-coronaria y de vasos supra aórticos. Hernia hiatal. Bocio multinodular.